Tomografía computada de tórax
Descripción de hallazgos: Neumotórax izquierdo de mínima cuantía. Imagen de laceración del parénquima pulmonar a nivel del segmento basal ántero-medial del lóbulo inferior izquierdo. En el extremo medial de dicha laceración se observa una imagen de condensación que posiblemente corresponde a un foco hemorrágico. Mínimo derrame pleural a izquierda con densidades en rango superior a las 30 UH lo que sugiere contenido hematico. Corazón de tamaño normal. No se observa derrame pericárdico. Enfisema en partes blandas de la pared torácica izquierda que se extiende hasta la base del cuello.
Impresión: Herida torácica penetrante izquierda con laceración pulmonar y pequeño neumotórax y hemotórax secundario.